Hallazgos: Aorta de calibre y trayecto normal. Aorta ascendente mide 28 mm, aorta descendente 19 mm. No se observan imágenes de aneurismas disecciones ni hematomas intramurales. Vasos supra aórticos de características normales. Tronco de la arteria pulmonar de 19 mm. No se observan defectos de llene endovasculares en arteria pulmonar compatibles con trombos. Corazón de tamaño normal. Relación VD / VI menor a 1. Ambos valores en rango normal. Prótesis valvular aórtica. No se observa linfonodos mediastínicos aumentados de tamaño. Superficies pleurales y pericardio sin alteraciones. Árbol traqueo bronquial y principal permeable. Pulmones adecuadamente insuflados, sin imágenes de condensación, ni nódulos mayores de 4 mm. Esqueleto torácico sin lesiones. Suturas de esternotomías indemnes. Estrecho contacto de la última asa con la pared libre de VD. En el segmento VI hepático se observa una lesión de aspecto de hemangioma de 15 mm y dos quistes simples renales de hasta 9 mm.
Impresión: Control de prótesis valvular aórtica sin evidencia de complicación.